TC de tórax
Hallazgos: Examen técnicamente adecuado, con buena opacificación de la arteria pulmonar y sus ramas. No se observan defectos de llene en el árbol arterial pulmonar compatibles con trombos. Tronco de la arteria pulmonar de 28 mm de diámetro. Cámaras cardiacas de tamaño conservado, con relación VD/VI < 1. Grandes vasos mediastínicos de calibre y trayecto conservados, con placas de ateromas marginales en el arco aórtico, origen de los vasos supraaórticos y en las arterias coronarias. Aumento de tamaño de los linfonodos paratraqueales superiores de forma bilateral, con tendencia a formar conglomerados de hasta 95 mm de diámetro mayor transverso. Linfonodos calcificados subcarinales e hiliares a derecha. Superficies pleurales y pericardio sin alteraciones. Árbol traqueo-bronquial principal permeable. No se observan imágenes de condensación ni nódulos de carácter sospechoso. Nódulo sólido en el segmento anterior del lóbulo superior derecho de 4 mm (imagen 108). Granulomas calcificados en el parénquima pulmonar a derecha, de mayor tamaño en el segmento superior del lóbulo inferior derecho (imagen 142) de 7 mm. Bandas atelectásicas subsegmentarias de los lóbulos inferiores, língula y lóbulo medio. Esqueleto torácico sin lesiones traumáticas ni infiltrativas evidentes. Adenopatias retroperitoneales de hasta 3 cm .
Impresión diagnóstica: Examen sin evidencias de tromboembolismo pulmonar. Adenopatías en mediastino anterosuperior y retroperitoneales , que pueden estar en el contexto de un síndrome linfoproliferativo. Ateromatosis Aorto-coronaria. Nódulo pulmonar derecho, de naturaleza indeterminada.